Hallazgos: Árbol traqueo-bronquial principal permeable. No se observan imágenes de condensación. Tenues opacidades reticulares subpleurales en zonas de declive, posiblemente hipoventilatorias. Nódulo de 6 mm en el segmento superior del LID y otro nódulo de 4 mm en la lingula. No se observa otros nódulos de carácter sospechoso. Superficies pleurales y pericardio sin alteraciones. Corazón de tamaño normal. Grandes vasos mediastínicos de trayecto y calibre normales. No se observan linfonodos mediastínicos aumentados de tamaño. Linfonodos calcificados en axila izquierda. Esqueleto torácico sin lesiones traumáticas ni infiltrativas evidentes. Ascenso de parte del fondo gástrico hacia el tórax.
Impresión diagnóstica: Nódulos pulmonares bilaterales de naturaleza indeterminada. Hernia hiatal.